Tomografía computada de tórax
Hallazgos: Tubo traqueostomía con su extremo distal cercano a la carina. Línea venosa subclavia derecha con su extremo distal en vena cava superior. Derrame pleural bilateral de cuantía importante, mayor a derecha, con fenómenos de atelectasia pasiva en ambos lóbulos inferiores y parte de los segmentos posteriores de los lóbulos superiores. En el lóbulo inferior derecho se observa un segmento hipodenso, que puede corresponder a un foco neumónico o un área infartada. Se observa una colección en la pared torácica derecha, a la altura del segundo y tercer arco costal anterior, donde se observa extravasación de medio de contraste, aparentemente desde el catéter subclavio. Cámaras cardíacas de tamaño normal. Tronco de la arteria pulmonar de calibre normal. No se observa derrame pericárdico.
Impresión: Derrame pleural bilateral, con fenómenos de atelectasia pasiva de los lóbulos inferiores e imagen que puede corresponder a un foco neumónico o infarto en el lóbulo inferior derecho. Hematoma de la pared torácica derecha, con aparente filtración desde la punción subclavia.